TC de tórax

Hallazgos:
Vía aérea principal permeable. Nódulo de 4 mm. en segmento apical del LII (img. 85). Ha disminuido de tamaño en comparación con examen de abril 2014. No se observan nuevos nódulos, ni focos de condensación. Pequeñas bandas atelectásicas en segmento medial de LM y en segmento lingular. No se observa derrame pleural. Superficies pleurales y pericárdicas sin alteraciones. Corazón de tamaño normal. Grandes vasos mediastínicos de calibre y trayecto normales. Ateromatosis de pared de arco aórtico. No se observan linfonodos mediastínicos mayores a 10 mm. de diámetro. Esqueleto toracico sin lesiones destructivas.

Impresión diagnóstica:
Pequeño nodulo pulmonar del LII, de menor tamaño con respecto a primer control.